Hallazgos:
Vía aérea principal permeable con secreciones adheridas a la pared traqueal posterior. Engrosamiento bronquial difuso. Pulmones sin imágenes de condensación ni nódulos sospechosos. Enfisema paraseptal leve. Foco de vidrio esmerilado subpleural en el segmento superior del lóbulo inferior derecho, sin bronquiectasias por tracción, que persiste en adquisición en prono. Superficies pleurales y pericardio sin alteraciones. Grandes vasos mediastínicos de calibre conservado. Corazón de tamaño conservado. No se observa linfonodos mediastínicos aumentadas de tamaño. No se observan lesiones óseas destructivas en el esqueleto torácico. Espondilosis dorsal leve. Pequeño nódulo hipodenso tiroideo derecho.

Impresión:
Tenue foco de vidrio esmerilado del lóbulo inferior derecho, inespecífico. Enfisema paraseptal leve. Pequeño nódulo tiroideo derecho.